Tomografía computada de tórax
Hallazgos: Árbol traqueo bronquial principal permeable. No se observan focos de condensación en el parénquima pulmonar. Banda atelectásica en el lóbulo inferior izquierdo. Pequeños nódulos pulmonares en ambos lóbulos superiores y lóbulo medio, menores de 4 mm (el del LM en imagen 186). No se observa derrame pleural ni neumotórax. Grandes vasos mediastínicos de trayecto y calibre normales. Pequeñas placas ateromatosas cálcicas en arco aórtico. Corazón de tamaño normal. No se observa derrame pericárdico. No se observa linfonodos aumentados de tamaño. Esqueleto torácico sin lesiones.
Impresión: Pequeños nódulos pulmonares bilaterales de naturaleza indeterminada. Banda atelectásica en el lóbulo inferior izquierdo.